Tomografía computada de tórax

Descripción de hallazgos:
Se logra adecuado contraste a nivel de arteria pulmonar y ramas segmentarias. Se observan defectos de llene sugerentes de trombos en arteria para el segmento basal lateral y posterior del lóbulo inferior derecho. Otro pequeño defecto en la arteria lingular superior. Arteria pulmonar a nivel de la bifurcación de calibre normal. Mide 29 mm. Cardiomegalia global, sin desviación de septo y con relación VD/VI menor a 1. Árbol tráqueo-bronquial principal permeable. Grandes vasos mediastínicos de calibre normal. Pulmones con signos de hipoinsuflación, sin imágenes de condensación. Se observan atelectasias basales bilaterales asoicados a fenómenos hipoventilatorios en zonas de declive. No se observa derrame pleural. No se observa linfonodos mediastínicos aumentados de tamaño. Dilatación esofágica con contenido líquido.

Impresión:
Imagenes sugerentes de tromboembolismo de ramas subsegmentarias. Dilatación esofágica. Atelectasias y fenómeos hipoventilatorios bibsasles.